Tomografía computada de tórax

Hallazgos:
Árbol traqueo-bronquial principal permeable. Leve enfisema pulmonar, de predominio paraseptal y en lóbulos superiores. Dos nódulos adosados a la pleura de 5 mm en el segmento apical del lóbulo superior derecho (imagen 28), y en la unión del segmento anterior y posterior del mismo lóbulo (imagen 53). Nódulo calcificado de 2 mm en el segmento basal lateral del lóbulo inferior derecho (imagen 136). No se observan imágenes de condensación. Superficies pleurales y pericardio sin alteraciones. Corazón de tamaño normal. Grandes vasos mediastínicos de trayecto normal. Dilatación aneurismática de la aorta ascendente con diámetro máximo de 54 mm. Ateromatosis cálcica parietal aórtica. No se observan linfonodos mediastínicos aumentados de tamaño. Esqueleto torácico sin lesiones traumáticas ni infiltrativas evidentes.

Impresión diagnóstica:
Leve enfisema pulmonar. Pequeños nódulos pulmonares derechos de aspecto benigno. Dilatación aneurismática de la aorta torácica.y ateromatosis cálcica aórtica.